TC DE TÓRAX
HALLAZGOS: Tubo endotraqueal con extremo distal en bronquio fuente izquierdo. Tráquea y bronquios principales permeables. Atelectasia parcial de lóbulo inferior izquierdo y língula. Atelectasia del segmento posterior del lóbulo superior derecho. Foco de condensación periférico apical derecho. Engrosamiento del intersticio axial y de septos interlobulillares, más evidentes en la base derecha. Derrame pleural bilateral leve, mayor a izquierda. Pericardio fino, sin evidencias de derrame. Corazón de tamaño normal. Calcificaciones coronarias. No se observa linfonodos mediastínicos aumentados de tamaño. Grandes vasos mediastínicos de trayecto y calibre conservados. Placas de ateroma parcialmente calcificadas aórticas. Catéteres venosos centrales yugular derecho y subclavio izquierdo, con extremos distales en vena cava superior y aurícula derecha, respectivamente. Sonda enteral avanzada a abdomen. Esqueleto torácico, con lesiones degenerativas multisegmentarias y acuñamiento de cuerpos vertebrales en el segmento dorsal medio y dorsolumbar. Tiroides heterogénea, con algunos nódulos hipodensos.
IMPRESIÓN DIAGNÓSTICA: Foco de condensación del lóbulo superior derecho. Atelectasias bilaterales. Derrame pleural bilateral leve. Algunos signos de edema pulmonar. Intubación monobronquial izquierda. Ateromatosis aortocoronaria. Fracturas vertebrales multisegmentarias.